Tomografía computada de tórax
Descripción de hallazgos: Examen con opacificación adecuada del tronco de la arteria pulmonar. No se observan defectos de llene compatibles con trombos en el árbol arterial pulmonar. Tronco de la arteria pulmonar mide 24 mm. Corazón de tamaño normal. Relación VD/VI menor a 1. Grandes vasos mediastínicos sin alteraciones. Arterias bronquiales menores de 2 mm. Placas ateromatosas calcificadas del arco aórtico. Superficie pleurales y pericardio sin alteraciones. No observo linfonodos mediastínicos aumentado de tamaño. Linfonodos hiliares derechos parcialmente calcificadas. Árbol traqueobronquial principal permeable. No observo lesión endobronquial evidente. Opacidades en vidrio esmerilado asociada a opacidades centrolobulillares del segmento apical del lóbulo superior derecho. No observo focos de condensación ni nódulos mayores a 4 mm Esqueleto torácico sin lesiones destructivas evidente.
Impresión: Opacidad en vidrio esmerilado y nodulillos centrolobulillares del LSD, que pueden corresponder a foco de hemorragia alveolar como primera posibilidad. Dado que no se puede descartar patología proliferativa subyacente se sugiere controlar. Ateromatosis aórtica.